Informe de TC de tórax
Hallazgos: Vía aérea principal permeable. No se observa focos de condensación ni nódulos pulmonares de carácter sospechoso. Atelectasia en banda lingular. No se observa derrame pleural. Grandes vasos mediastínicos de calibre normal, algunas calcificaciones parietales en la aorta descendente y en el origen de la arteria subclavia izquierda. Corazón de tamaño normal. Stent en arterias coronarias DA y derecha. No se observa derrame pericárdico. Finas calcificaciones en los velos de la válvula aórtica. Sin lesiones óseas de carácter agresivo. No se observan linfonodos mediastínicos mayores de 10 mm. Muy pequeña hernia hiatal por deslizamiento.
Impresión diagnóstica: Ateromatosis aórtica. Stent coronarios.